Tomografía computada de tórax
Descripción de hallazgos: Árbol tráqueo-bronquial principal de calibre normal y permeable. Pulmones bien insuflados. Bandas atelectásicas basales izquierdas. En el segmento apical del lóbulo superior derecho se observan opacidades en vidrio esmerilado, parcialmente definidas. No hay derrame pleural ni neumotórax. Aorta toráxica y troncos arteriales supra aórticos de calibre normal. Placa ateromatosa calcificada en aorta descendente. Arteria pulmonar aumentada de calibre, mide hasta 36mm. Corazón de tamaño normal, sin derrame pericardico. No se observa linfonodos mediastínicos mayores a 10 mm. Bazo aumentado de tamaño, mide hasta 13,7cm.
Impresión: Signos de hipertensión pulmonar. Opacidades en vidrio esmerilado en segmento apical de lóbulo superior derecho de naturaleza indeterminada. Controlar. Bandas atelectásicas basales izquierdas. Esplenomegalia.